INFORME DE TC DE TÓRAX
HALLAZGOS: Se obtiene contraste adecuado de la arteria pulmonar y sus ramas. Tronco de la arteria pulmonar de calibre normal. Trombos parcialmente oclusivos en ramas segmentarias basales del lobulo inferior derecho. Relación VD/VI menor a 1. Nódulo periférico de 5 mm en el segmento basal anterior del lobulo inferior derecho.